Tomografía computada de tórax
Descripción de hallazgos: Árbol tráqueo-bronquial principal permeable. Grandes vasos mediastínicos de trayecto y calibre normal. Pulmones bien insuflados, sin imágenes de condensación. Atelectasia subsegmentaria en lóbulo medio. Pequeño nódulo sólido de 3 mm en el segmento superior del lóbulo inferior izquierdo. Engrosamiento pleural localizado de 9 x 3mm en el lóbulo medio. No se observa derrame pleural. Linfonodos mediastínicos aumentados de tamaño paratraqueales superiores, de 8 mm.. Corazón de tamaño normal. Reservorio y catéter de quimioterapia ingresando por vía subclavia izquierda con extremo distal a nivel de vena cava superior.
Impresión diagnóstica: Pequeño nódulo pulmonar izquierdo de naturaleza indeterminada. Adenopatias mediastínicas.